Hallazgos: Tráquea y bronquios principales permeables. Aorta de trayecto y calibre normal. Extensas placas calcificadas en paredes aorticas. Tronco de la arteria pulmonar y arterias pulmonares principales levemente dilatadas. Placas calcificadas en las paredes de las ramas principales de la arteria pulmonar. Defectos de llene lineales en arteria interlobar derecha y defecto de llene periférico con disminución de calibre de arteria interlobar izquierda. No se observa linfonodos mediastínicos aumentados de tamaño. Dilatación de cámaras cardiacas derechas. Calcificaciones en el plano de la válvula aórtica y válvula mitral. Calcificaciones coronarias. Derrame pericárdico de gran cuantía. Algunas calcificaciones pericárdicas aisladas. Aumento de grosor de septos interlobulilares. Atenuación en mosaico en lobulos inferiores. Derrame pleural laminar a derecha. Pequeño nodulo tiroideo izquierdo. Moderada ascitis. Quistes renales bilaterales.
Impresión: Sin evidencias de neumonía. Edema pulmonar intersticial. Signos sugerentes de TEP crónico e hipertensión pulmonar, con sobrecarga de VD. Derrame pericárdico de gran cuantía.